TC DE TÓRAX
HALLAZGOS: En territorio vascular pulmonar no se observan defectos de llene que sugieran tromboembolismo. El tronco de la arteria pulmonar principal mide 34 mm. Ambos ventriculos son de tamaño límite superior. La relación ventrículo derecho -ventrículo izquierdo es menor de 1. Discreta cantidad de líquido pericárdico. Aorta torácica de calibre conservado. Llama la atención leve dilatación del esófago en dos tercios proximales y un engrosamiento parietal en el tercio distal concéntrico que disminuye significaticamente el lumen y que puede corresponder a una lesión neoplásica. Linfonodos mediastínicos superiores aumentados de tamñao, de hasta 15 mm. Tráquea y bronquios permeables, de calibre conservado. No se observan focos de condensación ni nódulos mayores de 3 mm. Opacidades de aspecto atelectásico subsegmentario basal posterior izquierdo. Colelitiasis como hallazgo incidental. Secuelas de fracturas costales y disminución de altura de cuerpos vertebrales dorsales inferiores.
IMPRESIÓN: Examen sin hallazgos de tromboembolismo pulmonar. Signos de hipertensión pulmonar. Engrosamiento de la pared esofágica y adenopatías mediastínicas que se sugiere estudiar dirigidamente.